Informe de TC de tórax
Descripción de hallazgos: Se logra adecuado contraste a nivel de arteria pulmonar y ramas segmentarias. No se observan defectos de llene sugerentes de trombos. Arteria pulmonar a nivel de la bifurcación de calibre aumentado hasta 42 mm. Cámaras cardiacas de tamaño aumentado, con prominencia de cavidades izquierdas, sin desviación de septo y con relación VD/VI menor a 1. Calcificaciones en el plano de la válvula Mitral. Árbol tráqueo-bronquial principal permeable. Grandes vasos mediastínicos de trayecto y calibre normal. Pulmones bien insuflados. Vidrio esmerilado difuso, con engrosamiento septal y peribroncovascular. Condensación basal izquierda. Derrame pleural bilateral. No se observa linfonodos mediastínicos aumentados de tamaño. Tubo endotraqueal a 20 mm de la carina.
Impresión diagnóstica: Examen negativo para tromboembolismo pulmonar. Signos de congestion pulmonar. Derrame pleural bilateral. Condensación basal izquierda. Cardiomegalia global con prominencia de cavidades izquierdas. Dilatación de tronco pulmonar lo que puede estar en contexto de hipertensión pulmonar.